Tomografía computada de tórax
Hallazgos: Árbol traqueo bronquial principal permeable. No se observan focos de condensación pulmonar ni nódulos. No se evidencia derrame pleural ni neumotórax. Grandes vasos mediastínicos de calibre y trayecto conservados. No se identifican adenopatías mediastínicas. Cámaras cardíacas de tamaño conservadas.
Impresión: Examen sin hallazgos patológicos.